TC de tórax
Hallazgos: Artefacto de movimiento respiratorio que dificulta la interpretación. Árbol tráqueo-bronquial principal permeable. No se observa focos de condensación. Nódulo de 3 mm en segmento basal posterior del LII (imagen 166), sin cambios. Superficies pleurales y pericardio sin alteraciones. Corazón de tamaño normal. Grandes vasos mediastínicos de trayecto y calibre normales. Tronco de la arteria pulmonar de 24 mm de diámetro. Placas parietales calcificadas en aorta y vasos supraaórticos. No se observa linfonodos mediastínicos aumentados de tamaño. Esqueleto torácico sin lesiones destructivas evidentes. Nódulo calcificado de 22 mm en la región mamaria derecha. Catéter de derivación ventrículo peritoneal en la región subcutánea anterior derecha.
Impresión: Sin evidencia de diseminación torácica de primario conocido. Nódulo pulmonar de comportamiento benigno. Ateromatosis aórtica.